TC de tórax

Descripción de hallazgos:
Árbol traqueo-bronquial principal permeable, con escasa secreción. Engrosamiento bronquial central moderado. Pulmones adecuadamente insuflados. No se observa focos de condensación. Prácticamente han desaparecido las áreas en vidrio esmerilado de estudio previo, persistiendo tenue área peribronquial en vidrio esmerilado en el segmento anterior de LSI. Leve enfisema de predominio paraseptal bilateral. No se observa nódulo en vidrio esmerilado descrito previamente. No se observa nódulos mayores a 4 mm. Bandas atelectásicas bibasales y atelectasia subsegmentaria lingular. Superficie pleural sin alteración. Corazón de tamaño normal. Derrame pericárdico leve, de menor cuantía que en estudio anterior. Grandes vasos sin cambios, con ateromatosis aórtica y supra-aórtica. No se observa adenopatías mediastínicas. No se observa lesiones óseas destructivas. Fractura del quinto arco costal anterior izquierdo, con signos de consolidación en evolución. Hernia hiatal por deslizamiento, con ascenso del fondo gástrico al tórax. Persiste nódulo mamario sólido derecho sin cambios.

Impresión:
Resolución del vidrio esmerilado difuso bilateral. Enfisema pulmonar leve. Hernia hiatal. Leve derrame pericárdico. Resto sin cambios significativos.